Tomografía computada de tórax

Hallazgos:
Árbol principal traqueo bronquial principal permeable. Se observa extenso derrame pleural derecho, de contorno convexo que no sigue la posición declive esperable, dado por tabicación. No se observa realce de de la pleura luego del uso de contraste endovenoso. No se observan realces nodulares pleurales a este nivel. Atelectasia pasiva de casi la totalidad de lóbulo inferior derecho y del lóbulo medio. No se observa neumotórax. No se observan nódulos pulmonares en los segmentos evaluables. Grandes vasos mediastínicos de calibre y trayecto normal. La aorta ascendente mide 29 mm y el tronco de la arteria pulmonar 21 mm. No se observa linfonodos mediastínicos aumentados de tamaño. Corazón de tamaño normal. No se observa derrame pericárdico. Circulación colateral en el esófago. Esqueleto óseo torácico sin lesiones. Hígado de contornos nodulares. Vesícula poco distendida, con contenido denso en su interior, sugerente de colelitiasis.

Impresión diagnóstica:
Severo derrame pleural derecho tabicado, con atelectasia pasiva de lóbulo inferior y lóbulo medio. Signos de daño hepático crónico y colelitiasis.